Hallazgos:
Árbol tráqueo-bronquial principal permeable. Grandes vasos mediastínicos de trayecto y calibre normal. En la corteza de ambos lobulos inferiores, se observa densidades reticulares intralobulillares y vidrio esmerilado, sugerentes de compromiso intersticial (no desaparece en los cortes en decúbito prono). Pequeños nodulos calcificados de aspecto residual en ambos lobulos superiores. Nodulo periferico de 2 mm de diámetro en el segmento basal anterior del LID. No se observa derrame pleural. Pequeños ganglios mediastínicos calcificados. Corazón de tamaño normal.

Impresión:
Pequeño nódulo pulmonar de naturaleza indeterminada en el lobulo inferior derecho. Compromiso intersticial cortical en ambos lobulos inferiores de carácter inespecifico.